Hallazgos:
Examen técnicamente adecuado, con buena opacificación de la arteria pulmonar y sus ramas. No se observan defectos de llene en el árbol arterial pulmonar compatibles con trombos. Tronco de la arteria pulmonar de 29 mm de diámetro. Cámaras cardiacas de tamaño conservado, con relación VD/VI < 1. Aorta torácica de trayecto y calibre normal. Placas de ateroma parcialmente calcificadas en la pared aórtica. Árbol traqueobronquial principal permeable. Bandas atelectásicas subsegmentarias basales derechas. Pequeño foco de condensación en el segmento apical del lóbulo inferior derecho. También se identifican otras tenues opacidades en vidrio esmerilado peribronquiales periféricas en los segmentos medial del lóbulo medio y anterior del lóbulo superior izquierdo. No se observan nódulos pulmonares mayores de 5 mm. . No se observan adenopatías hiliares o mediastínicas. Persiste dilatación del sistema ácigos y hemiácigos, secundario a estenosis de vena cava inferior. Hernia diafragmática posterior derecha con ascenso de tejido adiposo y parcial del riñón derecho, sin signos de complicación ni cambios significativos al comparar con estudios previos. Atelectasia pasiva pulmonar adyacente. Nódulo tiroideo izquierdo sin cambios significativos. Estructura ósea sin lesiones infiltrativas evidentes

Impresión diagnóstica:
Examen sin evidencia de trombo embolismo pulmonar. Pequeño foco de condensación y otros pequeños focos de atenuación en vidrio esmerilado bilaterales, de posible origen inflamatorio infeccioso. Hernia diafragmática derecha, sin cambios ni signos de complicación Atelectasias subsegmentarias basales derechas.